Tomografía computada de tórax
Hallazgos: Artefacto de movimiento respiratorio. Vía aérea principal permeable. Engrosamiento septal bilateral. Patrón de atenuación en mosaico pulmonar bilateral, con menor calibre de vasos en las áreas de menor atenuación. Áreas de vidrio esmerilado y engrosamiento septal liso. Pequeños focos de condensación/atelectasia bilaterales, predominantemente periféricos. No se observa derrame pleural derecho ni pericárdico. Leve derrame pleural izquierdo. Leve dilatación del tronco de la arteria pulmonar, mide 31 mm. Restantes grandes vasos mediastínicos de calibre normal. Corazón de tamaño normal. Adenopatías mediastínicas de hasta 10 mm. No se observan lesiones óseas de aspecto agresivo.
Impresión: Pequeños focos de condensación/atelectasia bilaterales, inespecíficos. Signos de edema pulmonar. Leve derrame pleural izquierdo. Patrón en mosaico pulmonar bilateral, posiblemente de origen vascular. Leve dilatación de la arteria pulmonar. Adenopatías mediastínicas.